Tomografía computada de tórax
Hallazgos: Árbol tráqueo-bronquial principal permeable. Grandes vasos mediastínicos de trayecto y calibre normal. El tronco de arteria pulmonar mide 28mm. Aorta ascendente mide 42 mm y su porción descendente 24 mm. Calcificaciones parietales aórticas. Pulmones bien insuflados, tenues opacidades bilaterales, mal definidas en vidrio esmerilado, mayores en lóbulo inferior izquierdo. No se observan nódulos. No se observa derrame pleural. No se observa linfonodos mediastínicos aumentados de tamaño. Corazón de tamaño normal. Cambios post-cirugía de revascularización. Valvuloplastía mitral. En región posterior de cuerpo, pedículo y apófisis transversa derecha de T8 se observa una lesión focal osteolítica, con densidad de partes blandas y bordes regulares, que compromete canal medular. Suturas de esternotomía sin signos de complicación.
Impresión: Opacidades en vidrio esmerilado basales bilaterales posiblemente de origen inflamatorio. Lesión osteolítica con compromiso de canal medular de T8, compatible con un implante secundario. Ateromatosis aortica.